INFORME DE TC DE TÓRAX
HALLAZGOS: Árbol tráqueo-bronquial principal permeable, con escasas secreciones traqueales. No se identifica imágenes de condensación. Enfisema de predominio centrolobulillar bilateral moderado, sin cambios. Engrosamiento pleuropulmonar apical izquierdo, con un nódulo retráctil parcialmente calcificado, de 11 mm (imagen 80, serie 1), sin cambios. Nódulos pulmonares sólidos bilaterales, 4 y 6 mm en el segmento apicoposterior del LSI (imágenes 60 y 109 respectivamente) y otra imagen nodular mal delimitada de 4 mm en el segmento anterior del lóbulo superior derecho (imagen 107), sin cambios. Pequeños nódulos pulmonares bilaterales de menos de 3 mm, algunos de ellos calcificados, sin variaciones significativas. No se observa aparición de nuevos nódulos. Superficie pericárdica sin alteraciones. Corazón de tamaño normal. Grandes vasos mediastínicos de trayecto y calibre normales. Ateromatosis calcificada aortocoronaria y de troncos supraaórticos. Linfonodos mediastínicos de 10 mm, sin variaciones. Pequeña lesión esclerótica de 5 mm en el sexto arco costal posterior derecho y de 7 mm en el cuerpo vertebral T10, compatibles con focos de enostosis, sin cambios ni aparición de nuevas lesiones. Nódulo tiroideo derecho hipodenso de 11 mm, sin cambios. Reservorio de quimioterapia pectoral derecho, con catéter con extremo distal en aurícula derecha.
IMPRESIÓN: Nódulos pulmonares bilaterales, estables en tamaño y número. Resto del examen sin variaciones significativas.